Descripción de hallazgos:
Tráquea y bronquios principales permeables. Acúmulo de secreciones en las paredes de la tráquea. Grandes vasos mediastínicos de trayecto y calibre normales. Escasas placas calcificadas en las paredes aórticas No se observa linfonodos mediastínicos aumentados de tamaño. Corazón de tamaño normal. Pericardio fino. Escasas calcificaciones en arterias coronarias. Tenues densidades centrolobulillares en el segmento apicoposterior de lóbulo superior izquierdo y segmento superior del lóbulo inferior derecho, que posiblemente correspondan a compromiso inflamatorio comprometiendo la vía aérea periférica.

Impresión diagnóstica:
Sin evidencia de diseminación intratorácica de su enfermedad. Imagenes sugerentes de compromiso inflamatorio en vía aérea periférica. Ateromatosis aórtica y coronaria leve.